Informe de TC de tórax

Hallazgos:
Árbol traqueo bronquial principal permeable. Atelectasias bibasales subsegmentarias. No se observa foco de condensación. Nódulo de 4 mm en el segmento lingular, benigno. Derrame pleural leve a derecha, sin signos de loculación. Pericardio sin alteraciones. Corazón de tamaño normal. Grandes vasos mediastínicos de calibre conservado. En el mediastino anterior, paracardiaca derecha, se identifica colección hidroaérea de 53 x 56 x 115 mm en sus principales ejes, con tubo de drenaje con su extremo distal supradiafragmatico, en el aspecto más postero-lateral del tórax izquierdo. El tubo de drenaje transcurre por el mediastino, en la colección descrita, y en el aspecto anterior del mediastino toma un recorrido intraabdominal. No se observan linfonodos mediastínicos mayores de 10 mm. Tiroides aumentada de tamaño con nódulo tiroideo hipodenso de 16 mm a derecha y nódulo tiroideo de 9 mm a izquierda. Esqueleto torácico sin lesiones traumáticas ni destructivas evidentes

Impresión:
Colección en mediastino anterior secundaria a reducción de hernia diafragmática operada. Leve derrame pleural a derecha. Atelectasias bibasales subsegmentarias. Nódulo pulmonar lingular, benigno. Nódulos tiroideos. Se sugiere estudio con US.